TOMOGRAFÍA COMPUTADA DE TÓRAX

HALLAZGOS:
Tráquea y bronquios principales permeables. Persisten las opacidades de relleno alveolar mal delimitadas en ambos lóbulos superiores, ha disminuido significativamente de tamaño la lesión ubicada hacia anterior en el segmento anterior de dicho lóbulo. Persisten sin variación significativa los múltiples focos nodulares de relleno alveolar y nódulos pulmonares presentes en ambos lóbulos inferiores, y lóbulo medio. No se han agregado nuevos nódulos pulmonares. Persiste el derrame pleural izquierdo de leve cuantía. Endoprótesis de aorta descendente, disección aórtica sin cambios significativos. Imagen de stent en arteria descendente anterior, sin variaciones. Derrame pericárdico de carácter leve, estable. No observo neumotórax.

IMPRESIÓN:
Disminución de tamaño de foco de consolidación anterior en el lóbulo superior derecho. El resto de los focos de consolidación así como los nódulos pulmonares visibles permanecen estables, no observo aparición de nuevas lesiones .